Tomografía computada de tórax

Descripción de hallazgos:
Árbol traqueo bronquial principal permeable. Pulmones sin imágenes de condensación. Persisten múltiples nódulos en vidrio esmerilado bilaterales de hasta 5 mm, que no han variado significativamente respecto a exámenes previos en número ni tamaño. Superficies pleurales y pericardio sin alteraciones. Corazón de tamaño normal. Grandes vasos mediastínicos de trayecto y calibre normales. Algunas placas de ateroma calcificadas aórticas. Reservorio de quimioterapia subcutáneo en región pectoral izquierda con catéter subclavio ipsilateral cuyo extremo distal se ubica en la vena innominada. No se observan linfonodos mediastínicos aumentados de tamaño. Esqueleto torácico sin lesiones destructivas. Nódulos tiroideos bilaterales de hasta 9 mm.

Impresión:
Nódulos pulmonares bilaterales en vidrio esmerilado de naturaleza indeterminada, estables. Ateromatosis aórtica.